Hallazgos: Árbol traqueo bronquial principal permeable. Escasas secreciones en tráquea proximal. No se observa imágenes de condensación. Ha aparecido pequeño nódulo de 3 mm adosado a vaso en el segmento apical del lóbulo superior derecho (imagen 79). No se observa nódulos mayores de 4 mm. Superficies pleurales y pericardio sin alteraciones. Corazón de tamaño normal. Grandes vasos mediastínicos de calibre y trayecto normales, permeables. Ateromatosis de la aorta descendente sin cambios. No se observa linfonodos mediastínicos mayores de 10 mm. Presencia de tejido tímico en mediastino anterior, sin cambios. Esqueleto torácico sin lesiones traumáticas ni infiltrativas evidentes. Reservorio subcutáneo en hemitórax izquierdo con catéter con extremo distal en vena cava superior.
Impresión diagnóstica: Pequeño nódulo pulmonar del lóbulo superior derecho de naturaleza indeterminada, de reciente aparición. Ateromatosis aórtica.